TOMOGRAFÍA COMPUTADA DE TÓRAX

DESCRIPCIÓN DE HALLAZGOS:
Examen en espiración, lo que limita su evaluación. Árbol traqueo-bronquial principal permeable. Persisten las opacidades en vidrio esmerilado difusas bilaterales asociadas engrosamiento septal, de similar extensión y densidad. El foco de condensación del lóbulo medio ha disminuido su extensión y densidad, actualmente solo se observa como un foco de vidrio esmerilado. Atelectasia pasiva parcial del lóbulo inferior derecho y aparición de una opacidad basal izquierda en banda, con aspecto de atelectasia. No han aparecido otras opacidades parenquimatosas. Derrame pleural derecho moderado, de discreta menor cuantía que en estudio previo, con densidad líquida, sin signos de loculación y derrame laminar a izquierda sin cambios. Corazón aumentado de tamaño. No se observa derrame pericárdico. Ateromatosis coronaria. Grandes vasos mediastínicos de calibre normal. Leve ateromatosis aórtica y de vasos supraaórticos. Catéter de hemodiálisis yugular derecho con extremo distal en aurícula derecha. Adenopatía paratraqueal superior derecha y paraaórticas de hasta 12 mm, sin cambios. Estructura ósea sin lesiones de aspecto agresivo.

IMPRESIÓN:
Signos sugerentes de congestión pulmonar, similar estudio previo. Menor densidad del foco de condensación del lóbulo medio descrito previamente. Derrame pleural moderado derecho de leve menor cuantía y laminar izquierdo, sin cambios. Cardiomegalia. Ateromatosis aortocoronaria y de vasos supraaórticos. Adenopatías mediastínicas sin variación.